Tomografía computada de tórax

Hallazgos:
Atelectasia global del pulmón derecho. En el lobulo superior derecho se observa una zona hipondensa redondeada, de aproximadamente 5,4 cm en el eje mayor. Extenso derrame pleural derecho con engrosamientos pleurales nodulares múltiples, de hasta 12 mm de diámetro. Nódulo pulmonar de 2 mm en el segmento superior de la língula. Nódulo pulmonar de 3 mm en relación a la cisura mayor del segmento lingular inferior. Nódulo en vidrio esmerilado de 4 mm, cercano a la cisura mayor en el segmento basal antero medial izquierdo. Nódulo de 2 mm en el segmento basal lateral izquierdo. Nódulo de 2 mm en el segmento basal lateral izquierdo, periférico. Nódulo de 2 mm en el segmento basal posterior izquierdo. Cavidades cardiacas de tamaño normal. No se observa derrame pericárdico. Numerosas adenopatías mediastínicas paracardíacas derechas de hasta 10 mm. Adenopatías paratraqueales derechas de 11 mm y subcarinal de 12 mm, con centro hipodenso. Algunas placas ateromatosas aórticas, sin estenosis significativa. Se observan múltiples lesiones líticas, con patrón de agresión permeativo en cuerpos vertebrales dorsales D1, D3, D7, D9 y lesiones costales levemente insuflantes en el séptimo arco costal anterior izquierda y sector arco costal posterior derecho, y clavícula izquierda.

Impresión:
Derrame pleural masivo derecho, asociado a engrosamientos nodulares de la pleura compatible con metástasis. Atelectasia global del pulmon con imagen hipodensa en el lobulo superior sospechosa de lesión neoplásica. Adenopatías mediastínicas y lesiones óseas líticas de aspecto agresivo, compatibles con implantes secundarios.